Descripción de hallazgos: Se obtuvo buena representación del tronco y las ramas de la arteria pulmonar. No se observan defectos de llenado sugerentes de trombos. Se observa una masa hiliar bilateral que determina disminución de calibre de bronquios segmentarios y de arterias segmentarias con presencia de calcificaciones puntiformes en su interior Calibre del tronco de la arteria pulmonar alcanza 3,7 cm. La relación entre el diámetro del ventrículo derecho y el ventrículo izquierdo es menor a 1. No se observa derrame pericárdico. En relación a la cisura menor se identifica condenación atelectásica que atraviesa toda la cisura, asi como tambien del segmetno superior izquierdo Nódulo sólido redondeado, bien delimitado, estrellado, con calcificaciones centrales en lóbulo inferior derecho, que mide 3,9 x 3,4 x 6 cm. Nódulo sólido redondeado en segmento lateral del lóbulo superior derecho que mide 7 mm, bien delimitado. Condensación basal posterior medial derecha asociada a derrame pleural. Adenopatias retroaorticas, paraorticas y en mediastino anterior. Enfisema basal derecho. El calibre de las arterias bronquiales se encuentra dentro de lo normal.
Impresión: Examen negativo para TEP. Masas hiliares y Nódulos pulmonares izquierdos. ¿Neo pulmonar? Condensación atelectasicas bilaterales. Adenopatias mediastínicas,